Hallazgos: Examen algo aspirado y con artefacto por movimiento. Árbol traqueo-bronquial principal permeable. Pulmones hipoinsuflados, sin imágenes de condensación ni nódulos mayores de 5 mm. Bandas atelectásicas en el lóbulo superior derecho y lóbulo inferior derecho. Atelectasias subsegmentarias en la língula y lóbulo inferior izquierdo. Superficies pleurales y pericardio sin alteraciones. No se observa derrame. Corazón aumentado de tamaño en forma global con leve prominencia de cavidades derechas. Aumento de calibre del tronco de la arteria pulmonar, mide hasta 41 mm de diámetro. Aorta de calibre y trayecto normal. Ateromatosis aórtica y coronaria y de troncos supraaórticos, identificando oclusión completa de la arteria carótida común izquierda desde su tercio proximal en el cuello, de aspecto ateromatoso. No se observan linfonodos mediastínicos aumentados de tamaño. Esqueleto torácico sin lesiones destructivas ni infiltrativas evidentes.
Impresión diagnóstica: Hipoinsuflación pulmonar con atelectasias bilaterales, principalmente en lóbulos inferiores. Aumento de calibre del tronco arteria pulmonar, sugerente de hipertensión pulmonar. Cardiomegalia global. Ateromatosis aortocoronaria y de troncos supraaórticos, con oclusión de aspecto ateromatoso de la carótida común izquierda desde su tercio proximal en el cuello.